Informe de TC de tórax

Descripción de hallazgos:
Vía aérea principal permeable. Traqueostomía bien situada. Focos de condensación y atelectasia de los lóbulos inferiores, que no han variado significativamente respecto a examen previo. No se observan nódulos pulmonares sospechosos. Leve derrame pleural bilateral, mayor izquierda, de leve menor cuantía que en examen previo. Grandes vasos mediastínicos permeables. Corazón de tamaño conservado. Linfonodos mediastínicos paratraqueales superiores e inferiores derechos, subaórticos y subcarinales aumentados de tamaño hasta 12 mm, de discreto mayor tamaño. Sonda enteral avanzada abdomen.

Impresión:
Atelectasia y condensación de lóbulos inferiores sin cambios significativos. Leve derrame pleural bilateral. Adenopatías mediastínicas.